TC de tórax
Descripción de hallazgos: Árbol tráqueo-bronquial principal permeable. Pulmones regularmente insuflados, sin imágenes de condensación. Moderada cantidad de material denso en la cavidad pleural izquierda con nivel hidroaéreo en su aspecto lateral. Leve neumotórax ocupando la región anterior del hemitórax izquierdo. No se observa linfonodos mediastínicos aumentados de tamaño. Corazón de tamaño normal. Grandes vasos mediastínicos de trayecto y calibre normales.
Impresión diagnóstica: Hemoneumotorax izquierdo de leve a moderada cuantía.